TOMOGRAFÍA COMPUTADA DE TÓRAX
DESCRIPCIÓN DE HALLAZGOS: Aorta de calibre normal. Pequeña placa calcificada en el tercio medio de la aorta descendente. No se observa imagen de disección. Tronco de la arteria pulmonar de calibre normal, permeable. Árbol tráqueo-bronquial principal permeable. Pulmones bien insuflados, sin sombras de condensación. Escasas imágenes de enfisema paraseptal en los lobulos superiores. No se observa derrame pleural. No se observa linfonodos mediastínicos aumentados de tamaño. Corazón de tamaño normal.
IMPRESIÓN: Sin signos sugerentes de diseccion aórtica